TC de tórax

Hallazgos:
Árbol tráqueo-bronquial principal permeable. Grandes vasos mediastínicos de trayecto y calibre normal. Pulmones bien insuflados. Condensación asociados a densidades lineales en base izquierdo sugerente de contusión pulmonar. No se observa derrame pleural. No se observa linfonodos mediastínicos aumentados de tamaño. Corazón de tamaño normal. Fractura costal del arco posterior de la costilla 12° a izquierda. Fractura de los arcos anteriores de las costillas 6° a 11° izquierda.

Impresión:
Fracturas costales izquierdas de 6° a 12°. Pequeño foco de contusión pulmonar basal izquierdo.